TC DE TÓRAX

HALLAZGOS:
Examen limitado por artefacto de movimiento respiratorio. Traquea y bronquios fuentes permeables. Tubo endotraqueal con extremo a 46 mm de la carina. Persiste condensación y atelectasia que compromete gran parte de los lóbulos inferiores y las regiones posteriores de los lóbulos superiores sin variaciones significativas. Leve derrame pleural bilateral, con discreta disminución a izquierda. No se observa neumotórax. Pequeñas imágenes nodulares pulmonares derechas, la mayor de 6 mm. Grandes vasos mediastínicos de calibre conservado. Corazón de tamaño normal. Linfonodos mediastínicos de tamaño normal. Catéter venoso yugular derecho con extremo en vena cava superior. Sonda enteral con extremo infradiafragmático.

IMPRESIÓN:
Condensación y atelectasia de lóbulos inferiores y parte de los lóbulos superiores, sin variaciones significativas. Leve derrame pleural derecho y laminar a izquierda. Resto del estudio sin cambios significativos.